TC DE TÓRAX

DESCRIPCIÓN DE HALLAZGOS:
Tráquea y bronquios principales permeables. Bandas atelectásicas en ambas bases pulmonares. No se identifica derrame pleural. Corazón de tamaño conservado. No se identifica derrame pericárdico. Aorta de calibre conservado, permeable al igual que sus ramas. No se identifica linfonodos mediastínicos mayores de 10 mm. de diámetro. Aumento de las partes blandas en hemitórax izquierdo con dudosa irregularidad de contornos óseos de las costillas 9 y 10.

IMPRESIÓN:
Atelectasias en ambas bases pulmonares. Aumento de volumen de las partes blandas del hemitórax izquierdo con focos de contusión ósea en costillas 9 y 10.